DESCRIPCIÓN DE HALLAZGOS:
Árbol traqueo-bronquial principal permeable. Leve enfisema centrolobilillar bilateral difuso. No se observan imágenes de condensación ni nódulos. Superficies pleurales y pericadio sin alteraciones Corazón de tamaño normal. Grandes vasos mediastínicos de calibre y tamaño normales. El tronco de la arteria pulmonar mide 26 mm. La aorta ascendente mide 38 mm y la descendente 29 mm de diámetro respectivamenete, con algunas placas ateromatosas en su pared. No se observan linfonodos mediastínicos aumentados de tamaño. Esqueleto torácico sin alteraciones. *

IMPRESIÓN DIAGNÓSTICA:
Enfisema centrolobulillar bilateral. Leve ateromatosis aórtica.